DESCRIPCIÓN DE HALLAZGOS:
Árbol traqueobronquial principal permeable. Alteración difusa del parénquima pulmonar caracterizado por: bronquiectasias y bronquioloectasias por tracción, opacidad reticular fina intralobulillar, escasa opacidad en vidrio esmerilado en las mismas zonas del retículo, dicha alteraciones se distribuyen en ambos campos comprometiendo tanto el centro como la periferia, de predominio basal. No se observan panalización. No se observa focos de consolidación. Superficies pleurales y pericardio sin alteraciones. No se observan linfonodos mediastínicos aumentados de tamaño. Corazón de tamaño normal. Grandes vasos mediastínicos de trayecto y calibre normales. Placas de ateroma calcificadas en aorta y coronarias. Cambios degenerativos en columna vertebral dorsolumbar Esófago levemente dilatado, con escaso contenido hidroaéreo. Pequeña hernia hiatal. En imagen de abdomen superior se observa aerobilia.

IMPRESIÓN:
Enfermedad pulmonar difusa fibrosante, con patrón de posible UIP. Ateromatosis aortocoronaria Aerobilia